TC DE TÓRAX
HALLAZGOS: Árbol traqueo-bronquial principal permeable. Con respecto a estudio previo existe un mayor grado de insuflación pulmonar, con resolución total de la atelectasias subsegmentarias de los lóbulos inferiores. La mayoría de los nódulos pulmonares han aumentado de tamaño. A modo de ejemplo un nódulo del LSI (imagen 62) actualmente mide 10 mm (medía 6 mm). Un nódulo del LSD (imagen 52), actualmente mide 4,5 mm (medía 3 mm). Superficies pleurales y pericardio sin alteraciones. Corazón de tamaño normal. Pericardio fino Grandes vasos mediastínicos de trayecto y calibre conservado. No se observan linfonodos mediastínicos aumentados de tamaño. Reservorio de QT sobre el musculo pectoral derecho, con extremo distal del catéter ubicado en aurícula derecha.
IMPRESIÓN: Control Ca de Colon. Aumento de tamaño de las metástasis pulmonares .